Informe de TC de tórax

Descripción de hallazgos:
Árbol tráqueo-bronquial principal permeable. Grandes vasos mediastínicos de trayecto y calibre normal, con algunas calcificaciones en arco áortico. Opacidades nodulares irregulares, en ambos ápices pulmonares, la mayor de ellas de 15 mm. en el segmento apical del LSD. Se observan infiltrados reticulares, engrosamientos interlobulillares algunas áreas en vidrio esmerilados subpleurales, bilaterales de predominio basal. Al comparar con examen anterior han aumentado las opacidades reticulares y los signos de fibrosis. Atelectasia completa del lóbulo medio de aspecto cicatricial, sin cambios. No se observa derrame pleural. Adenopatías hiliares, para traqueales, subcarinales de hasta 15 mm. de diámetro menor. Corazón de tamaño normal. Vía venosa central, con su extremo distal en vena cava superior.

Impresión diagnóstica:
Enfermedad pulmonar intersticial con elementos de fibrosis que ha progresado al comparar con examen anterior y puede ser secundaria a toxicidad a drogas. Adenopatías mediastínicas e hiliares. Atelectasia del lóbulo medio.